INFORME DE TC DE TÓRAX

Hallazgos. Traumatismo con contusión torácica anterior y posterior. Hallazgos. Tráquea y bronquios de calibre normal, permeables. Algunos artefactos de movimiento respiratorio en ambas bases pulmonares. No se identifican áreas de condensación ni lesiones nodulares pulmonares. No hay evidencias de derrame pleural ni neumotórax. Corazón de tamaño y configuración normales. Arteria pulmonar de calibre normal. Aorta calibre y trayecto normales. Tronco vasculares supraaórticos de calibres conservados. No se identifican adenopatías mediastino ni axilares. Pared del tórax continua. Fracturas flexocompresivas T5-T6. No se identifican otros rasgos de fractura. Cálculo de 4 mm en grupo calicial medio renal izquierdo

IMPRESIÓN:
Fracturas en cuerpos vertebrales de T5 y T6. Nefrolitiasis izquierda.